HALLAZGOS:
Árbol traqueo-bronquial permeable. No se observan focos de condensación. Linfonodo cisural derecho- Superficies pleurales y pericardio sin alteraciones. Corazón de tamaño normal. Grandes vasos mediastínicos de trayecto y calibre normales. No se observan linfonodos mediastínicos aumentados de tamaño. Engrosamiento nodular parietal hacia anterior en el tercio medio del esófago a la altura de T6, de 20 mm de diámetro, de contornos bien definidos y homogéneo. Esqueleto torácico sin lesiones traumáticas ni infiltrativas evidentes.

IMPRESIÓN DIAGNÓSTICA:
Lesión nodular parietal del esófago en tercio medio, de aspecto no agresivo, que puede corresponder a un leiomioma. Resto del examen sin hallazgos patológicos.